TC de tórax

Hallazgos:
Tráquea y bronquios fuentes permeables, con algunas secreciones en el lumen. Oclusión por secreciones del bronquio para el lóbulo inferior izquierdo y de algunos bronquios segmentarios del lóbulo inferior derecho. Leve engrosamiento bronquial difuso. Focos de condensación que comprometen los segmentos posterior y apicoposterior de los lóbulos superiores derecho e izquierdo, respectivamente y condensación y atelectasia parcial del lóbulo inferior izquierdo. No se observa nódulos sospechosos. Derrame pleural laminar bilateral. Grandes vasos mediastínicos de calibre conservado, con calcificaciones parietales aórticas. Corazón de tamaño normal. Calcificaciones coronarias y en el anillo mitral. No se observa derrame pericárdico. No se identifica adenopatías mediastínicas. Esqueleto torácico sin lesiones infiltrativas. Cambios degenerativos en columna vertebral.

Impresión diagnóstica:
Focos de condensación bilaterales compatibles con neumonía multifocal, con signos de obstrucción bronquial por secreciones en el lóbulo inferior izquierdo. Derrame pleural laminar bilateral. Ateromatosis aortocoronaria.